HALLAZGOS: No se observan defectos de llene sugerentes de trombos. Arteria pulmonar a nivel de la bifurcación de calibre normal, mide 25 mm. Grandes vasos mediastínicos de trayecto y calibre normal. La aorta ascendente mide 37 mm y la descendente 24 mm. Ateromatosis aórtica que compromete principalmente el cayado y la aorta descendente. Cámaras cardiacas aumentadas de tamaño, sin desviación de septo y con relación VD/VI menor a 1. Calcificación de la válvula aórtica. Válvula tricúspide. Árbol tráqueo-bronquial principal permeable. Pulmones bien insuflados, sin imágenes de condensación. Opacidades reticulares en lóbulo medio y língula, asociado a engrosamiento peribronquiales y escasas bronquiolectasias por tracción. No se identifica panalización. Se identifica atelectasia parcial del segmento superior del LII, con calcificaciones, mide 30 x 13 x 29 mm No se observan nódulos mayores de 4 mm No se observa derrame pleural. No se observa linfonodos mediastínicos aumentados de tamaño.
IMPRESIÓN: Atelectasia cicatricial con calcificaciones del segmento superior del LII. Incipientes áreas de fibrosis pulmonar en relación a lóbulo medio y línqula, sin características de UIP. Valvulopatía aórtica. Ateromatosis aórtica.